HALLAZGOS:
Tubo endotraqueal en posición baja, con su extremo distal a 1,2 cm de la carina. Derrame pleural laminar bilateral con componente intracisural a izquierda. Bandas atelectásicas en ambos lóbulos inferiores. Tenue foco de opacidad en vidrio esmerilado en lóbulo superior derecho. No se observa linfonodos mediastínicos aumentados de tamaño. Cámaras cardiacas discretamente aumentadas de tamaño. No se observa derrame pericárdico. Línea venosa con su extremo distal insinuándose en aurícula derecha. Calcificaciones parietales aórticas. Tronco de la arteria pulmonar de calibre en el límite normal superior.

IMPRESIÓN:
Derrame pleural laminar bilateral. El foco de atenuación en vidrio esmerilado del lóbulo superior derecho puede corresponder a un foco infeccioso. Bandas atelectásicas de los lóbulos inferiores.